Informe de TC de tórax

Hallazgos:
Examen técnicamente adecuado, con buena opacificación de la arteria pulmonar y sus ramas. No se observan defectos de llene en el árbol arterial pulmonar compatibles con trombos. Tronco de la arteria pulmonar de 20 mm de diámetro. Cámaras cardiacas de tamaño conservado, con relación VD/VI < 1. Calcificaciones coronarias. Grandes vasos mediastínicos sin alteraciones. Calcificaciones parietales aórticas No se observan linfonodos mediastínicos aumentados de tamaño. Árbol traqueo-bronquial principal permeable. Pulmones adecuadamente insuflados, sin imágenes de condensación. Pequeños nódulos pulmonares sólidos bilaterales de hasta 4 mm en los segmentos anterior del LSD, basal anterior del LID y apicoposterior del LSI y lingular superior, aparentemente sin variaciones significativas. Banda atelectásica subsegmentaria anteromedial del LLI y lóbulo medio. Escasa cantidad de derrame pleural bilateral, algo mayor a derecha.No se observa neumotórax. Acuñamiento de cuerpo vertebral T6 y T7. Dos nódulos tiroídeos, uno de 4 mm en el lóbulo tiroideo izquierdo y otro en el lóbulo derecho, que mide 23mm, heterogéneo, con calcificaciones

Impresión:
Examen sin evidencias de tromboembolismo pulmonar. Nódulos pulmonares bilaterales de aspecto indeterminado. Escaso derrame pleural. Nódulos tiroideos bilaterales. Fractura de T6 y T7. Ateromatosis aortocoronaria.